TC DE TÓRAX

HALLAZGOS:
Examen técnicamente adecuado, con buena opacificación de la arteria pulmonar y sus ramas. No se observan defectos de llene en el árbol arterial pulmonar compatibles con trombos. Tronco de la arteria pulmonar de 21 mm de diámetro. Cámaras cardiacas de tamaño conservado, con relación VD/VI < 1. Grandes vasos mediastínicos sin alteraciones. Ateromatosis parcialmente calcificada del arco aórtico y de los vasos supraaórticos. No se observan linfonodos mediastínicos aumentados de tamaño. Superficies pleurales y pericardio sin alteraciones. Árbol traqueo-bronquial principal permeable. Pulmones adecuadamente insuflados, sin imágenes de condensación ni nódulos mayores de 6 mm. Esqueleto torácico sin lesiones. Imagen calcificada de 7 mm en el lóbulo tiroideo izquierdo. Pequeña hernia hiatal por deslizamiento.

IMPRESIÓN:
Examen sin evidencias de tromboembolismo pulmonar. Imagen calcificada de 7 mm en el lóbulo tiroideo izquierdo, indeterminada. Pequeña hernia hiatal.